Informe de TC de tórax
Descripción de hallazgos: Árbol tráqueo-bronquial principal permeable. Ha disminuido el engrosamiento bronquial. El pulmón izquierdo está disminuido de volumen. Los focos de relleno alveolar han disminuido notoriamente, persistiendo vidrio esmerilado y algunos focos periféricos peribroncovasculares en el lóbulo inferior derecho, lóbulo medio y pulmón izquierdo, asociados a engrosamiento septal liso. Ha disminuido el derrame pleural izquierdo, actualmente leve. Derrame laminar a derecha. No se observa nódulos sospechosos. Corazón de normal. Pericardio sin alteraciones. Calcificación del anillo mitral. Grandes vasos mediastínicos de trayecto y calibre normal. Ateromatosis cálcica del arco aórtico, aorta descendente, vasos supraaórticos y coronarias. No se observa linfonodos mediastínicos aumentados de tamaño. Esqueleto sin lesiones infiltrativas.
Impresión: Significativa disminución de los focos de relleno alveolar bilaterales. Derrame pleural izquierdo leve actualmente. Ateromatosis aorto-coronaria y de vasos supraaórticos.